Descripción de hallazgos:
Arbol tráqueo bronquial principal permeable. Múltiples opacidades en patrón reticular intralobulillar de predominio periférico y basal, de menor cuantía que examen previo. Han regresado casi totalmente los focos de condensación. Enfisema subpleural basal derecho sin cambios respecto a examen previo. Nódulos de 5 mm. y 14 mm de aspecto sólido en el segmento lateral del lóbulo medio sin cambios respecto a examen previo. Corazón de tamaño normal. Grandes vasos mediastínicos de trayecto y calibre normales. Adenopatías en el grupo IV L, IV R, V, XI bilateral y un conglomerado en el grupo VII (subcarinal), que impresiona de igual tamaño que en examen previo. Esqueleto torácico sin lesiones. Reservorio de quimioterapia ubicado en región pectoral izquierda con su extremo distal a nivel de vena cava superior.

Impresión:
Disminución del compromiso parenquimatoso intersticial al comparar con examen previo. Nódulos pulmonares y adenopatía mediastínica e hiliares bilaterales, sin cambios.